Descripción de hallazgos: Tráquea y bronquios fuentes permeables. Grandes vasos mediastínicos de calibre y trayecto conservado. Calcificaciones parietales a nivel del arco aórtico y aorta descendente y en arterias coronarias. Pulmones bien insuflados. En relación al segmento posterior del lóbulo superior derecho se observan algunas bandas atelectásicas con calcificación central de hasta 9 mm. y bronquiectasias por tracción. Esto se asocia a pequeños nódulos menores de 5 mm. con calcificaciones y algunas opacidades nodulares sólidas. En relación al segmento medial del lóbulo medio derecho se observan algunos nódulos calcificados. No observo derrame pleural ni neumotórax. Corazón de tamaño conservado. Calcificaciones a nivel de los senos valvulares. No observo linfonodos aumentados de tamaño. Cambios quirúrgicos en la región mamaria derecha.
Impresión diagnóstica: Sin evidencias de diseminación secundaria en el tórax. Cambios cicatriciales en el lóbulo superior derecho. Aterosclerosis aórtica y coronaria.